Hallazgos:
Árbol tráqueo-bronquial principal permeable. Grandes vasos mediastínicos de trayecto y calibre normal. Pulmones bien insuflados, sin imágenes de condensación. Opacidades nodulares densas, irregulares asociadas a bandas fibrosas ubicadas en segmentos apical y posterior del lóbulo superior derecho, de aspecto cicatricial. Dilatación bronquial cilíndrica en el lóbulo medio con leves cambios inflamatorios peribronquiales. No se observa derrame pleural. No se observa linfonodos mediastínicos aumentados de tamaño. Corazón de tamaño normal. Bazo aumentado de tamaño de 14 cm.

Impresión diagnóstica:
Cambios cicatriciales en el lóbulo superior derecho. Bronquiectasias en el lóbulo medio. Esplenomegalia.